Informe de TC de tórax
Descripción de hallazgos: Árbol tráqueo-bronquial principal permeable. Grandes vasos mediastínicos de trayecto y calibre normales, La Aorta ascendente mide 34 mm y su porción descendente alcanza los 23 mm. El tronco de la arteria pulmonar mide 30 mm. Calcificaciones parietales en arteria Aorta y coronarias. Finas calcificaciones en vena cava superior. Pulmones bien insuflados, sin imágenes de condensación ni nódulos. Foco de fibrosis paravertebral basal medial del LID. No se observa derrame pleural. No se observa linfonodos mediastínicos aumentados de tamaño. Corazón de tamaño normal. Catéter de quimioterapia con reservorio anterior a pectoral mayor izquierdo, con su extremo distal en tronco venoso braquiocefálico izquierdo.
Impresión diagnóstica: Examen sin hallazgos sugerentes de neumonia. Aterosclerosis aortica y coronaria.